TC de tórax
Descripción de hallazgos: Leve ascenso diafragmático izquierdo. Arbol tráqueo-bronquial principal permeable. En el segmento apical del lóbulo superior derecho se identifica una opacidad pulmonar focal de contornos espiculados, con broncograma aéreo, halo en vidrio esmerilado que contacta la pleura mediastínica, que mide 30 x 28 mm en el plano axial. Se observan otros dos pequeños nódulos de hasta 3 mm en el segmento lateral del lóbulo medio (imagen 78) y segmento lateral del lóbulo inferior derecho (imagen 104). De los opacidades nodulares en vidrio esmerilado de 12 y 16 mm en los segmentos anterior de lóbulo superior izquierdo y lingular (imágenes 43 y 80, respectivamente). Otros pequeños nódulos en vidrio esmerilado en los segmentos anterior (imagen 48) y ápico-posterior (imágenes 37 y 45) del lóbulo superior izquierdo. No se observa derrame pleural. No se identifica adenopatías mediastínicas. Corazón de tamaño normal. Calcificaciones coronarias. Vasos mediastínicos de calibre y trayecto normal. Ateromatosis calcificada aórtica. No se identifica lesiones óseas torácicas destructivas. Nódulo hipodenso tiroideo en el istmo de 18 mm. Quiste exofítico renal derecho de aspecto simple de 47 mm,
Impresión: Opacidad pulmonar focal del lóbulo superior derecho de aspecto sospechoso de lesión neoplásica. Nódulos en vidrio esmerilado pulmonares izquierdos, con dos lesiones dominantes, de naturaleza indeterminada. Ateromatosis aórtica calcificada.